Hallazgos: Vía aérea principal permeable. Foco de condensación peribroncovascular del lóbulo superior izquierdo asociado a dilatación bronquial, sin cambios. Retículo fino periférico bilateral asociado a algunas bronquiolectasias por tracción, con discreto gradiente craneocaudal, sin panalización, que ha permanecido estable. No se observaron nódulos pulmonares de carácter sospechoso ni derrame pleural. Leve enfisema paraseptal. Grandes vasos mediastínicos permeables, la arteria pulmonar aumentada de calibre, mide 32 mm. Placas de ateroma parcialmente calcificadas parietales aórticas. Corazón de tamaño normal, no se observa derrame pericárdico. Calcificaciones coronarias. No se observa adenopatías. Reservorio de quimioterapia subcutáneo en pared torácica anterior derecha, con extremo de catéter en vena cava superior. Sin lesiones óseas de aspecto agresivo.
Impresión diagnóstica: Sin evidencia de diseminación torácica. Foco de condensación crónico del lóbulo superior izquierdo. Enfermedad pulmonar difusa con algunos elementos de fibrosis, con patrón de probable neumonía intersticial usual. Dilatación de la arteria pulmonar. Ateromatosis aortocoronaria.